TC de tórax
Hallazgos: Árbol traqueo-bronquial principal permeable. Leve derrame pleural derecho. No se observa imágenes de condensación. Bandas parenquimatosas periféricas en lóbulo medio y lóbulos inferiores, mayor a derecha, de aspecto atelectásico. No se observa nódulos sospechosos. Pericardio sin alteraciones. Corazón de tamaño normal. Grandes vasos mediastínicos de trayecto y calibre normales. No se observa linfonodos mediastínicos aumentados de tamaño. Pequeños linfonodos hiliares de 8 mm, inespecíficos. Esqueleto torácico sin lesiones traumáticas ni infiltrativas evidentes. Pequeño nódulo tiroideo izquierdo hipodenso de 7 mm.
Impresión: Leve derrame pleural derecho.